TC DE TÓRAX

HALLAZGOS:
Examen técnicamente adecuado, con buena opacificación de la arteria pulmonar y sus ramas. Imágenes lineales centrales hipodensas en las ramas lobar inferior derecha, para el segmento basal posterior del lóbulo inferior derecho, anterior de lóbulo superior izquierdo, lingular compatibles con trombos. También se observa defectos de lleno hipodensos en las ramas para los segmentos basal lateral y basal posterior del lóbulo inferior izquierdo, las que se encuentran significativamente disminuidas de calibre. Tronco de la arteria pulmonar de 25 mm de diámetro, normal. Cámaras cardiacas de tamaño conservado, con relación VD/VI < 1. Calcificaciones en arterias coronarias. Aorta de calibre normal. Ateromatosis cálcica aórtica y de vasos supraaórticos. Linfonodo paraesofágico aumentado de tamaño hasta 8 mm, inespecífico. Resto de linfonodos mediastínicos de tamaño normal. Superficies pleurales y pericardio sin alteraciones. Árbol traqueo-bronquial principal permeable. Opacidad pulmonar focal periférica en el segmento basal posterior del lóbulo inferior izquierdo, de aspecto atelectásico. Mínimo enfisema paraseptal. Retículo intralobulillar en el aspecto declive de ambas bases pulmonares, puede corresponder a fenómenos de hipoinsuflación. No se observa nódulos pulmonares sospechosos. Esqueleto torácico sin lesiones traumáticas ni infiltrativas evidentes.

IMPRESIÓN DIAGNÓSTICA:
Signos de TEP bilateral de aspecto reciente, sin signos de sobrecarga ventricular derecha. Signos de tromboembolismo pulmonar crónico del lóbulo inferior izquierdo. Mínimo enfisema pulmonar. Ateromatosis cálcica aórtica, coronaria y de vasos supraaórticos.